TC DE TÓRAX

HALLAZGOS:
Árbol traqueo bronquial principal permeable. Engrosamiento bronquial bilateral de contornos liso. No se identifican imágenes de condensación ni nódulos intrapulmonares. Aumento de atenuación en vidrio esmerilado bilateral de distribución preferentemente centrolobulillar, asociado a engrosamiento de las cisuras y algunas imágenes de engrosamiento septal basal. Pequeña área que impresiona de atrapamiento aéreo en relación al segmento apical anterior del lóbulo superior izquierdo. Corazón aumentado de tamaño a expensas principalmente del ventrículo izquierdo. Pericardio sin alteraciones. Derrame pleural bilateral leve, mayor a derecha. Grandes vasos mediastínicos de trayecto y calibre conservado. El tronco de la arteria pulmonar mide 29 mm y la raíz de la aorta mide aproximadamente 36 mm. Ateromatosis cálcica en relación a los vasos supraaórticos, callado aórtico y arterias coronarias. Linfonodos aumentados de tamaño y presencia de adenopatía en relación paratraqueal inferior derecha. Incidentalmente se identifica extensa y lesión de aspecto quístico espontáneamente densa renal izquierda. . Nódulo calcificado axilar izquierdo.

IMPRESIÓN DIAGNÓSTICA:
Cardiomegalia. Signos de edema pulmonar intersticial. Derrame pleural bilateral, mayor a derecha. Ateromatosis aórtica, de arterias coronarias y vasos supraaórticos. Ascitis leve a moderada. Lesión quística densa renal izquierda, correlacionar con exámenes previos.